Tomografía computada de tórax

Descripción de hallazgos:
Arbol tráqueo bronquial principal permeable. Pulmones adecuadamente insuflados, sin imágenes de condensación ni nódulos. Se observa significativa reducción de las opacidades reticulares y en vidrio esmerilado descritos en el examen anterior. No identifico bronquiectasias ni bronquioloectasias. Se observan tenues opacidades en vidrio esmerilado en relación al segmento posterior del lóbulo inferior basal posterior y superior del lóbulo inferior derecho, marginales. Superficies pleurales y pericardio sin alteraciones. Corazón de tamaño normal. Grandes vasos mediastínicos de trayecto y calibre normales. Se observan algunas placas ateromatosas calcificadas marginales de la pared aórtica. Tronco de la arteria pulmonar mide 29 mm. Pequeña placa calcificada del tronco de la arteria coronaria izquierda. No se observan linfonodos mediastínicos aumentados de tamaño. Incurvación escoliótica de convexidad derecha de la columna dorsal, asociada a espondilosis multisegmentaria.

Impresión:
Resolución de los elementos de fibrosis y neumonía organizada visibles en el examen previo. Ateromatosis aórtica y coronaria.